Tomografía computada de tórax
Hallazgos: Árbol traqueo-bronquial principal permeable. Algunos tapones mucosos en bronquios para el lóbulo inferior izquierdo. Engrosamiento bronquial bilateral. No se observa foco de condensación. Nódulo sólido triangular de 4 mm en el segmento anterior de lóbulo superior derecho (imagen 176), posiblemente linfonodo. Nódulo calcificado en el segmento apicoposterior de lóbulo superior izquierdo, benigno. Nódulo sólido de 6 mm adosado al bronquio para el segmento basal lateral del lóbulo inferior derecho (imagen 214). Nódulo subpleural de 5 mm basal anteromedial del lóbulo inferior izquierdo. Moderado enfisema centrolobulillar bilateral y paraseptal leve. Bandas parenquimatosas bibasales. No se observa derrame pleural. Corazón de tamaño normal. Superficie pericárdica sin alteraciones. Grandes vasos mediastínicos de trayecto y calibre conservados. Extensa ateromatosis aórtica con predominio de placas hipodensas, de superficie irregular en la aorta descendente. Algunos linfonodos prevasculares derechos e hiliares de hasta 10 mm. Cambios degenerativo dorsolumbares. En el esqueleto torácico no se observa lesiones óseas destructivas.
Impresión: Nódulo pulmonar del lóbulo inferior derecho, de naturaleza indeterminada. Moderado enfisema pulmonar. Extensa ateromatosis aórtica.